Informe de TC de tórax
Hallazgos: Árbol traqueo-bronquial principal permeable, con escasos fenómenos de impactación mucosa hacia la periferia. Pulmones sin imágenes de condensación ni nódulos sospechosos. Algunos pequeños nódulos pulmonares bilaterales calcificados, benignos. Superficies pleurales y pericárdica sin alteraciones. Corazón de tamaño normal. Grandes vasos mediastínicos de trayecto y calibre normales. No se observa linfonodos mediastínicos aumentados de tamaño. Linfonodo periesofágico de 8 mm. Esqueleto torácico sin lesiones destructivas ni infiltrativas evidentes. Defecto óseo central parcial del tercio inferior del cuerpo esternal, de aspecto constitucional. Leve aumento de tamaño tiroideo, con nódulo hipodenso irregular a derecha de 15 mm. Pequeña hernia hiatal por deslizamiento. Leve engrosamiento parietal concéntrico del tercio distal del esófago, sin alteraciones del tejido circundante.
Impresión diagnóstica: Bocio leve y nódulo tiroideo derecho. Leve engrosamiento parietal del esófago distal, que puede ser de origen inflamatorio. Pequeña hernia hiatal.